Informe de TC de tórax

Descripción de hallazgos:
Pulmones adecuadamente insuflados. Nódulo de 2 mm en el segmento apical del LSD. Nódulo de 2 mm en el segmento anterior del LSD. Nódulo de 3 mm yuxtadiafragmatico en el segmento basal lateral del LID. Nódulo de 2,7 mm en el segmento apical del LII Nódulo de 3 mm en el segmento lingular inferior. No se observa linfonodos mediastínicos aumentados de tamaño. No se observa derrame pleural ni neumotórax. Cámaras cardíacas de tamaño normal.